TC de tórax
Hallazgos: Árbol tráqueo-bronquial principal permeable. Abundantes bronquectasias quísticas a nivel de los segmentos posterior del lóbulo superior derecho y superior del lóbulo inferior derecho, además del segmento superior y segmentos basales del lóbulo inferior izquierdo. Grandes vasos mediastínicos de trayecto y calibre normal. Pulmones bien insuflados, sin imágenes de condensación. Leve patrón en mosaico bibasal. Se observa un pequeño nódulo calcificado de 3mm de diámetro en el segmento superior del lóbulo inferior izquierdo y otro de similares características de 2.5mm en segmento posterior del lóbulo superior derecho. No se observa derrame pleural. Leve engrosamiento pleural apical mayor a derecha. Se observan algunos linfonodos mediastínicos de hasta 10mm a nivel paratraqueal inferior derecho. Corazón de tamaño normal. Placas de ateroma calcificadas en arco aórtico y aorta descendente.
Impresión: Extensas bronquiectasias quísticas bilaterales de predominio basal. Patrón de bronquiolitis obliterativa. Ateromatosis cálcica de la aorta.